INFORME DE TC DE TÓRAX

DESCRIPCIÓN DE HALLAZGOS:
Vía aérea principal permeable. No se identifican imágenes de condensación ni nódulos sospechosos. Superficies pleurales y pericardio sin alteraciones. Grandes vasos mediastínicos de calibre normal, permeables. Corazón de tamaño normal. No se identifican linfonodos mediastínicos aumentados de tamaño. Esqueleto torácico sin lesiones infiltrativas evidentes. Cambios de aspecto secuelar en relación al 4º arco costal anterior derecho, sin cambios.

IMPRESIÓN:
Examen sin evidencia de diseminación torácica de primario conocido.